Informe de TC de tórax
Hallazgos: Adecuado contraste arterio-pulmonar y ramas principales. No se observa defecto de llene sugerentes de trombos. Tronco de la arteria pulmonar de calibre normal, mide 19 mm. Cámaras cardíacas de tamaño conservado, con una relación ventrículo derecho-ventrículo izquierdo menor a 1. Aorta de calibre normal y con algunas de ateroma parietales. Linfonodos mediastínicos menores de 10 mm. Enfisema paraseptal y centro acinar bilateral, de predominio en lóbulos superiores. No se observa neumotórax ni derrame pleural. Imagen hipodensa hepática derecha de 13 mm., que puede corresponder a quiste. Una calcificación hepática y algunas calcificaciones esplénicas de hasta 8 mm.
Impresión: Examen sin evidencias de tromboembolismo pulmonar. Enfisema pulmonar.